INFORME DE TC DE TÓRAX

HALLAZGOS:
Tráquea y bronquios principales permeables. No se observan focos de condensación pulmonar. El nódulo pulmonar del segmento apical del lóbulo superior derecho ha disminuido de tamaño, mide actualmente 4,7 mm. El nódulo paraaórtico izquierdo también ha disminuído de tamaño , mide 4 mm. No han aparecido otros nódulos. Grandes vasos de configuración y calibre conservado. Corazón de tamaño normal. No se observan linfonodos mediastínicos aumentados de tamaño.

IMPRESIÓN:
Disminución de tamaño de los nódulos pulmonares visualizados en estudio previo.